HALLAZGOS:
Examen técnicamente adecuado, con buena opacificación de la arteria pulmonar y sus ramas. No se observa defectos de llene en el árbol arterial pulmonar que sugieran trombos. Tronco de la arteria pulmonar de calibre normal, 21 mm de diámetro. Leve aumento de tamaño de la aurícula izquierda, con relación VD/VI < 1. Aorta elongada con placas de ateroma parcialmente calcificadas. Resto de los grandes vasos mediastínicos sin alteraciones. No se observa linfonodos mediastínicos aumentados de tamaño. Superficies pleurales y pericardio sin alteraciones. Árbol traqueo-bronquial principal permeable. Pulmones sin imágenes de condensación ni nódulos sospechosos. Algunas opacidades reticulares en segmentos posteriores y atelectasias subsegmentarias basales posteriores bilaterales. Cisura accesoria en el lóbulo superior izquierdo. Algunos pequeños nódulos pulmonares bilaterales calcificados, benignos. Esqueleto torácico sin lesiones traumáticas ni infiltrativas evidentes. Dispositivo marcapasos pectoral izquierdo, con cables continuos cuyos extremos distales de ubican en aurícula y ventrículo derechos. Leve enfisema de las partes blandas de la pared torácica superior izquierda. Pequeña calcificación de 3 mm en la mama derecha.

IMPRESIÓN:
Examen sin evidencias de tromboembolismo pulmonar. Ateromatosis aórtica.